Hallazgos:
Árbol traqueo-bronquial principal permeable. Patrón de relleno alveolar que compromete todo el lóbulo inferior izquierdo y los segmentos posteriores del lóbulo inferior derecho, así como algunos focos de condensación a nivel lingular y del lóbulo medio. Superficies pleurales sin alteraciones. Mínimo engrosamiento pericárdico Corazón de tamaño normal. Grandes vasos mediastínicos de trayecto y calibre normales. No se observan linfonodos mediastínicos aumentados de tamaño.

Impresión:
Hallazgos compatibles con neumonia aspirativa en ambos campos pulmonares. Mínimo engrosamiento pericárdico.